TC DE TÓRAX
HALLAZGOS: Vía aérea principal permeable. Engrosamiento bronquial difuso, con algunas impactaciones mucosas. Nódulo sólido de 5 mm intracisural derecho (imagen 124), compatible con linfonodo. Nodulo en vidrio esmerilado 6 mm (imagen 233) en segmento basal posterior del LID. No se observa imágenes de condensación ni nódulos sospechosos. Bandas atelectásicas en ambos lóbulos inferiores. Superficies pleurales y pericardio sin alteraciones. Corazón de tamaño normal. Grandes vasos mediastínicos de calibre normal. El tronco de la arteria pulmonar mide 24 mm. No se observan linfonodos mediastínicos mayores de 10 mm. No se identifica lesiones óseas de aspecto agresivo. Nódulo tiroideo calcificado de 6 mm en el lóbulo derecho.
IMPRESIÓN: Engrosamiento bronquial difuso e imágenes de impactación mucosa bronquial .